INFORME DE TC DE TÓRAX

HALLAZGOS:
Vía aérea principal permeable, con secreciones en la tráquea. No se observa foco de condensación ni nódulos sospechosos. Superficies pleurales lisas. No se observa derrame pleural. Corazón de tamaño normal. Calcificaciones coronarias. Grandes vasos del mediastino de calibre normal, permeables. Mínima ateromatosis aórtica cálcica. Reservorio de quimioterapia en hemitórax derecho, con catéter cuyo extremo se encuentra en la aurícula derecha. No se observa adenopatías mediastínicas. Esqueleto torácico sin lesiones destructivas.

IMPRESIÓN:
Examen sin evidencias de diseminación torácica. Mínima ateromatosis aortocoronaria cálcica.